Descripción de hallazgos:
Árbol traqueo-bronquial principal permeable. Pulmones sin imágenes de condensación ni nódulos sospechosos. Superficies pleurales y pericardio sin alteraciones. Corazón de tamaño normal. Grandes vasos mediastínicos de trayecto y calibre normales. Placas de ateroma parcialmente calcificadas en la aorta descendente. No se observa linfonodos mediastínicos aumentados de tamaño. Linfonodos hiliares de hasta 9 mm, inespecíficos. Esqueleto torácico sin lesiones.

Impresión diagnóstica:
Ateromatosis aórtica.